Tomografía computada de tórax

Hallazgos:
Tráquea y bronquios permeables, de calibre conservado. Leve engrosamiento bronquial bilateral. Pulmones hipoinsuflados. No se observan focos de condensación ni nódulos. Leve derrame pleural bilateral asociado a atelectasia pasiva adyacente. Grandes vasos de trayecto y calibre conservado. Corazón aumentado de tamaño. Pericardio sin alteraciones. Linfonodos hiliares y mediastínicos normales. Electrodos de marcapaso con extremo en ventrículo derecho. Edema de pared torácica a izquierda.

Impresión:
Sin hallazgos sugerentes de enfermedad neoplásica pulmonar. Leve derrame pleural bilateral. Cardiomegalia. Edema de pared torácica izquierda.